TC de tórax

Hallazgos:
Vía aérea principal permeable. No se observa focos de condensación. Pequeño nódulo de 3 mm en el segmento anterior del lóbulo superior derecho (imagen 107). Nódulo de 4 mm en segmento lateral del lóbulo medio (imagen 140). Nódulo de 5 mm en situación subpleural en el segmento basal anterior del lóbulo inferior derecho (imagen 203). Superficies pleurales lisas. No se observa derrame pleural. Corazón de tamaño normal. Grandes vasos del mediastino de calibre normal. Linfonodos mediastínicos de tamaño normal. Estructura ósea conservada. Discreta irregularidad de las corticales en el extremo anterior del quinto arco costal derecho.

Impresión diagnóstica:
Imagen sospechosa de una fractura no desplazada costal derecha, a correlacionar con hallazgos al examen físico. Pequeños nódulos pulmonares sugerentes de linfonodos.